HALLAZGOS:
Examen técnicamente adecuado, con buena opacificación de la arteria pulmonar y sus ramas. No se observan defectos de llene en el árbol arterial pulmonar compatibles con trombos. Tronco de la arteria pulmonar de 23 mm de diámetro. Cámaras cardiacas de tamaño conservado, con relación VD/VI < 1. Grandes vasos mediastínicos sin alteraciones. No se observan linfonodos mediastínicos aumentados de tamaño. Superficies pleurales y pericardio sin alteraciones. Árbol traqueo-bronquial principal permeable. Pulmones sin imágenes de condensación. Nódulo sólido de 6 mm en el segmento superior del LSI (imagen 108), sin cambios. Bandas retractiles de aspecto cicatricial en ambos ápices pulmonares, asociadas a bronquiectasias, mayores en el lóbulo inferior izquierdo, sin cambio. Esqueleto torácico sin lesiones óseas destructivas ni traumáticas evidentes.

IMPRESIÓN DIAGNÓSTICA:
Examen sin evidencias de tromboembolismo pulmonar. Nódulo pulmonar sólido izquierdo, sin cambios. Cambios cicatriciales en ambos ápices pulmonares, asociado a bronquiectasias en el LSI.